TC de tórax

Hallazgos:
Tráquea y bronquios principales permeables. Atelectasias subsegmentarias de lóbulo medio y língula. No se observan focos de condensación ni nódulos pulmonares de carácter sospechoso. No se observa derrame pleural ni pericárdico. Engrosamiento pericárdico difuso leve cambios de aspecto residual postquirúrgico en el mediastino anterior, con una imagen densa alargada con densidad de partes blandas de 9 mm de espesor. Cable epicárdico derecho. Corazón de tamaño conservado. Prótesis valvular tricuspídea. Grandes vasos mediastínicos de calibre conservado. Ateromatosis aórtica y coronaria. No se observa linfonodos aumentados de tamaño. Fractura no consolidada del cuerpo esternal del tercio inferior con desplazamiento anterior del fragmento distal, sin cambios. Suturas metálicas esternales continuas. No se observan colecciones paraesternales. No se observan otras lesiones traumáticas ni lesiones óseas infiltrativas. Tiroides aumentada de tamaño, con pequeños nódulos calcificados.

Impresión diagnóstica:
Bocio nodular. Ateromatosis aortocoronaria. Fractura del cuerpo esternal.